INFORME DE TC DE TÓRAX
HALLAZGOS: Tráquea y bronquios principales permeables. Pulmones de volumen normal, sin áreas de consolidación. No observo derrame pleural ni pericárdico. Corazón de tamaño normal. Vasos del mediastino de calibre y trayecto conservado, no observo adenopatías mediastínicas. En ventana ósea no se observa lesiones destructivas. Incidentalmente se ve signos de una hemitiroidectomía derecha con crecimiento del lóbulo izquierdo. Las imágenes del abdomen superior muestran una imagen hipodensa del lóbulo hepático izquierdo, probablemente un quiste.
IMPRESIÓN: Sin hallazgos de significado patológicos.